Descripción de hallazgos: Árbol traqueobronquial principal permeable. Algunas bronquiectasias cilíndricas en el LII. No se observa focos de condensación. Aparición de nódulo pulmonar sólido de 5 mm en el segmento posterior del LSI (imagen 126) y otro nódulo de 4 mm en la língula (imagen 165). Nódulo pulmonar sólido de 5 mm en el segmento posterior del LSD (imagen 121), que previamente medía 4 mm y de 3 mm en el segmento apical del lóbulo superior derecho que previamente medía 2 mm (55). Nódulos de 4 mm en el segmento anterior del LSD (imagen 137) y de 4 mm en el segmento medial del LM (imagen 168), sin cambios. Algunas opacidades micronodulares agrupadas en segmento medial del LII, asociadas a leve retracción del parénquima adyacente. Sin derrame pleural ni engrosamientos pleurales. Grandes vasos mediastínicos de calibre normal. Aorta torácica descendente proximal algo dilatada, mide 36 mm. No se observa linfonodos mediastínicos aumentados de tamaño. Corazón de tamaño normal, sin derrame pericárdico. Esqueleto óseo torácico sin lesiones de aspecto agresivo. Hernias diafragmáticas posteriores bilaterales con contenido adiposo.
Impresión diagnóstica: Aparición de dos pequeños nódulos pulmonares del LSI y leve aumento de tamaño de dos nódulos pulmonares derechos.